Informe de TC de tórax
Hallazgos: Árbol traqueo-bronquial principal permeable. Pulmones sin imágenes de condensación. Tenue foco en vidrio esmerilado en el segmento ápico-posterior del LSI. Pequeños quistes pulmonares asilados bilaterales. Nódulo de 5mm ubicado en el segmento superior del LID (imagen 145), sin cambios al comparar con estudio previo. Además se observan otros pequeños nódulos no mayores de 3 mm. Superficies pleurales y pericardio sin alteraciones. Corazón de tamaño normal. Grandes vasos mediastínicos de trayecto y calibre normales. Escasa atetomatosis calcificada de la aorta descendente. No se observan linfonodos mediastínicos aumentados de tamaño. Pequeño linfonodo prevascular de 6 mm. Esqueleto torácico sin lesiones traumáticas ni infiltrativas evidentes. Hernia hiatal por deslizamiento.
Impresión: Foco de vidrio esmerilado superior izquierdo sin variaciones. Nódulo pulmonar derecho sin cambios. Hernia hiatal.